TC DE TÓRAX

DESCRIPCIÓN DE HALLAZGOS:
Examen técnicamente adecuado, con buena opacificación de la arteria pulmonar y sus ramas. No se observan defectos de llene endovasculares en el árbol arterial pulmonar compatibles con trombos. Moderado neumotórax izquierdo, asociado a gruesa banda atelectásica basal ipsilateral y opacidades en árbol en brote en el segmento basal posterior derecho. Enfisema subcutáneo cervical anterior. Tronco de la arteria pulmonar de 21 mm diámetro. Relación VD/VI < 1. Ambos valores en rango normal. Grandes vasos mediastínicos sin alteraciones. Linfonodos mediastínicos de tamaño normal. Corazón de tamaño normal. Superficies pleurales y pericardio sin alteraciones. Árbol traqueo-bronquial principal permeable, con tubo endotraqueal, con su extremo a 23 mm de la carina.

IMPRESIÓN:
Examen negativo para tromboembolismo pulmonar. Neumotórax moderado izquierdo.